Tomografía computada de tórax

Descripción de hallazgos:
Árbol tráqueo bronquial principal permeable. Pulmones bien insuflados. No se observan imágenes de condensación. Numerosos nódulos en ambos campos pulmonares, los cuales tienen igual tamaño respecto a examen previo, excepto el mayor de ellos ubicado en el lóbulo inferior izquierdo que presenta una diferencia de no más de 1 mm. No se observan aparición de nuevos nódulos. Cambio post actínico en ambos ápices pulmonares, sin variación. Corazón de tamaño normal. Grandes vasos mediastínicos de calibre y trayecto habitual. Calcificaciones aórticas y coronarias parietales. Pleural y pericardio sin alteraciones. No se observan linfonodos mayores a 10 mm. No se observa lesiones óseas destructivas.

Impresión:
Nódulos pulmonares sin cambios significativos.